TC de tórax
Hallazgos: Neumotórax derecho de leve a moderada cuantía en relación a múltiples bulas en la periferia de ambos lóbulos superiores de hasta 4 cms a derecha y 2,5 cms a izquierda, asociado a mínimo derrame pleural izquierdo. No hay imágenes de condensación ni nódulos en los parénquimas No hay adenopatías Corazón de tamaño normal Traquea y bronquios principales de calibre conservado.